Informe de TC de tórax
Descripción de hallazgos: Se ha instalado un tubo pleural en la región basal derecha. En este estudio sin contraste se observa una disminución del derrame pleural basal derecho. El derrame pleural izquierdo es laminar y persiste similar sin cambios. Las atelectasias de los lóbulos medio e inferior derechos, así como en bandas bilaterales, persisten sin cambios respecto a previo. No han aparecido nuevos focos de condensación. Tronco de la arteria pulmonar dilatado, mide 35 mm, similar a estudio previo. Aorta y venas pulmonares sin alteraciones. Los linfonodos cervicales inferiores, paratraqueal ionferior izquierdo, mamarios derechos y retrocrural derecho persisten aumentados de tamaño, sin cambios respecto a previo. Resto sin cambios.
Impresión: Disminución del derrame pleural derecho. Atelectasia del lóbulo medio y lóbulo inferior derecho sin cambios. Dilatación arterial pulmonar, similar a previo. Adenopatías cervicales inferiores y mediastínicas sin cambios.